Informe de TC de tórax

Descripción de hallazgos:
Árbol tráqueo-bronquial principal permeable. Focos de relleno alveolar de distribución peribronquial en los lóbulos inferiores, más evidente a derecha. Foco peribronquial central en el lóbulo superior izquierdo. También se observan focos aislados en el resto del parénquima ya sea de relleno alveolar o vidrio esmerilado. Nódulo de 5 mm en el lóbulo inferior izquierdo (imagen 176) Superficie pleural y pericardio sin alteraciones. Corazón aumentado de tamaño. Calcificaciones coronarias. Grandes mediastínicos y supra-aórticos de calibre normal. Elongación aórtica con calcificaciones parietales. Calcificación en relación a la luz de la aorta abdominal infra renal. ¿Disección? No se observa linfonodos mediastínicos mayores a 10 mm ni derrame pleural. Algunos linfonodos calcificados hiliares derechos. Aplastamiento del cuerpo vertebral de T12, Quiste renal derecho de aspecto simple. Vesícula biliar con contenido denso, probablemente barro biliar.

Impresión:
Pequeños focos de condensación de predominio basal derecho. Si bien pudieran corresponder a imágenes residuales de un compromiso infeccioso en regresión, sus características radiológicas plantean el diagnóstico de neumonia organizada. Nódulo pulmonar, de naturaleza indeterminada. Probable de disección crónica aórtica infrarrenal. Ateromatosis cálcica aorto-coronaria.